Hallazgos: Árbol traqueo-bronquial principal permeable. Pulmones adecuadamente insuflados. No se observa focos de condensación. Nódulo pulmonar paracisural izquierdo que impresiona corresponder a linfonodo pulmonar. No se observa otros nódulos mayores a 4 mm. No se observa derrame pleural ni pericárdico. Corazón de tamaño normal. Grandes vasos mediastínicos de trayecto y calibre normales. No se observan linfonodos mediastínicos mayores de 10 mm. Pequeña hernia hiatal por deslizamiento. Esqueleto torácico con signos de patología degenerativa. No se observa lesiones traumáticas ni destructivas.
Impresión diagnóstica: Examen sin evidencia de diseminación intratorácica. Pequeña hernia hiatal.